Tomografía computada de tórax

Descripción de hallazgos:
Tráquea y bronquios principales permeables de calibre conservado. El foco de condensación periférica del segmento a nivel del lóbulo medio descrito en examen previo con presencia de pequeñas calcificaciones, sin variaciones con respecto a estudio anterior. No se observan nódulos pulmonares mayores de 3 mm. Grandes vasos mediastínicos de trayecto y calibre normal, con placas calcificadas en aorta y origen de la arteria subclavia izquierda. Corazón de tamaño normal. Pericardio y pleura normales. No se observa derrame pleural. Densidades lineales en el segmento lingular inferior, de aspecto residual, sin cambios. Pequeños nódulos pulmonares calcificados bilaterales.

Impresión diagnóstica:
Pequeño foco de condensación periférico del segmento medial del lóbulo medio, sin cambios con respecto a examen previo, posiblemente organizado.